Tomografía computada de tórax

Descripción de hallazgos:
Vía aérea principal permeable. No se identifican focos de condensación. Quiste pulmonar de 11 mm en el segmento basal lateral del lóbulo inferior derecho, sin significado patológico. Sin imágenes de derrame pleural. Elongación de vasos supraaórticos. Grandes vasos mediastínicos permeables y de calibre normal. Mínima ateromatosis cálcica aórtica. Corazón de tamaño normal, no se observa derrame pericárdico. Linfonodos mediastínicos de tamaño normal. Sin lesiones óseas de aspecto agresivo.

Impresión:
Sin evidencia de diseminación torácica. Mínima ateromatosis cálcica aórtica.